Informe de TC de tórax

Hallazgos:
Vía aérea principal permeable. Divertículo traqueal posterolateral derecho. No se observa focos de condensación. Dos nódulos pulmonares sólido de 5 y 4 mm en el segmento apicoposterior de lóbulo superior izquierdo (imagen 70 y 26, serie 3). No se identifica derrame pleural. Grandes vasos mediastínicos permeables y de calibre conservado. Calcificaciones parietales aórticas. Corazón de tamaño normal. No se observa derrame pericárdico. Calcificaciones en arterias coronarias. Hernia hiatal por deslizamiento. Engrosamiento parietal difuso del esófago. No se observaron adenopatías. Foco esclerótico en cabeza humeral derecha, pudiera ser un foco de enostosis.

Impresión:
Pequeños nódulos pulmonares apicales izquierdos de naturaleza indeterminada. Ateromatosis aortocoronaria. Hernia hiatal. Engrosamiento parietal esofágico difuso, puede ser de origen inflamatorio.